Hallazgos: Examen limitado por artefacto de movimiento. Árbol traqueo-bronquial principal permeable, con algunas secreciones. Ascenso diafragmático derecho. Atelectasias subsegmentarias basales derechas. No se observan focos de condensación. Nódulos completamente calcificados de 13 y 11 mm en el segmento superior del lóbulo inferior izquierdo y otros menores de 4 mm en el mismo lóbulo, asociados a algunas opacidades lineales y retracción de la cisura adyacente, sugerentes de lesiones residuales. Superficies pleurales y pericardio sin alteraciones. La arteria pulmonar mide 30 mm. Aorta de calibre normal. Ateromatosis cálcica aórtica. Corazón de tamaño conservado. Calcificaciones coronarias. Linfonodos mediastínicos de tamaño conservado, algunos con calcificaciones. No se observan lesiones óseas traumáticas ni sustitutivas del esqueleto torácico. Aumento de tamaño tiroideo con algunos nódulos hipodensos de hasta 15 mm y otros parcialmente calcificados. Fracturas costales derechas de aspecto antiguo.
Impresión diagnóstica: Cambios de aspecto residual en el lóbulo inferior izquierdo. Bocio nodular. Ateromatosis aórtica y coronaria.